Informe de TC de tórax

Hallazgos:
Árbol tráqueo-bronquial principal permeable. Grandes vasos mediastínicos de trayecto y calibre normal. Aterosclerosis coronaria Pulmones bien insuflados. Se observan algunas opacidades en vidrio esmerilado en relación a segmento superior del LID, LMD y segmento apical del LSD No se observa derrame pleural. No se observa linfonodos mediastínicos aumentados de tamaño. Corazón de tamaño normal.

Impresión diagnóstica:
Focos de vidrio esmerilado de aspecto inespecífico, podrían corresponder a focos inflamatorios. Se sugiere controlar.